Hallazgos:
Tubo traqueal a la altura de la carina, insinuado hacia bronquio fuente derecho. Derrame pleural bilateral, asociado a condensación atelectásica de los lóbulos inferiores. Leve aumento de densidad en vidrio esmerilado en ambos pulmones mayor en las regiones superiores, puede estar dado por redistribución vascular. Grandes vasos de calibre y configuración conservada. Leve derrame pericárdico. Corazón de tamaño normal. No se observa linfonodos hiliares o mediastínicos aumentados de tamaño. Catéter de Swan Ganz con extremo en arteria pulmonar derecha. Balón de contrapulsación aórtica con extremo proximal en aorta descendente a la altura de hilio izquierdo. Tubo de drenaje en la región pectoral derecha.

Impresión:
Derrame pleural bilateral. Condensación atelectásica bilateral. Tubo traqueal apoyado en la carina. Leve derrame pericárdico.